Informe de TC de tórax
Descripción de hallazgos: Árbol traqueo-bronquial principal permeable. Pulmones adecuadamente insuflados, sin imágenes de condensación ni nódulos sospechosos. Superficies pleurales y pericardio sin alteraciones. Corazón de tamaño normal. Grandes vasos mediastínicos sin alteraciones. Linfonodos paracardiacos y paratraqueal superior derecho de hasta 11 mm. Esqueleto torácico sin lesiones.
Impresión: Examen sin evidencias de foco infeccioso pulmonar. Linfonodos paracardiacos y paratraqueal superior derecho.